Informe de TC de tórax

Descripción de hallazgos:
Zona de disminución de calibre de tráquea extratorácica de hasta 9 mm, posiblemente secuelar. Secreciones en el bronquio fuente izquierdo. Algunas bronquiectasias y bronquiolectasias cilíndricas en el lóbulo inferior izquierdo. Atelectasia cicatricial del lóbulo superior derecho, con numerosas bronquiectasias varicosas y atelectasia cicatricial parcial del lóbulo medio. Enfisema centroacinar moderado de predominio hacia lóbulos superiores. Áreas de vidrio esmerilado y de relleno alveolar asociadas a quistes, de distribución subpleural , que compromete los segmentos apicoposterior de lóbulo superior izquierdo y basales del lóbulo inferior izquierdo, de menor cuantía con respecto a control previo. Han disminuido algunas opacidades alveolares peribroncovasculares del lóbulo inferior derecho y han aparecido focos de vidrio esmerilado los segmentos basales de lóbulo inferior derecho y anterior del lóbulo superior izquierdo. Disminución de la densidad del parénquima pulmonar, especialmente en las bases, con escaso número estructuras vasculares. Superficies pleurales y pericárdica sin alteraciones. Corazón de tamaño normal. Grandes vasos mediastínicos de calibre normal, permeables. Linfonodo prevascular de 11 mm, sin cambios significativos. Acuñamiento anterior de los cuerpos vertebrales T12 y L1. Cambios degenerativos en columna dorsal. Secuelas de fracturas costales posteriores izquierdas. Foco esclerótico en la cabeza humeral derecha, de aspecto no agresivo. Nódulo subcutáneo sólido vascularizado en pared torácica derecha, sin cambios.

Impresión:
Examen sin evidencias de diseminación torácica. Atelectasia cicatricial del lóbulo superior derecho y parcial del lóbulo medio. Resolución parcial de los focos de relleno alveolar en esmerilado del pulmón izquierdo y aparición de focos de vidrio esmerilado en la base derecha y lóbulo superior izquierdo, que puede ser de origen inflamatorio. Enfisema pulmonar. Algunos signos de bronquiolitis constrictiva. Adenopatía prevascular y nódulo subcutáneo derecho, estables. Fracturas vertebrales dorsolumbares.